Informe de TC de tórax
Hallazgos: Árbol traqueo-bronquial principal permeable. No se observa imágenes de condensación. Nódulo pulmonar de 3 mm en el segmento apical del lóbulo superior derecho (imagen 63). Nódulo subpleural de 4 mm en el segmento basal anterior del lóbulo inferior derecho (imagen 249). Mínimo enfisema pulmonar. Engrosamiento pleural focal con pequeña calcificación en el segmento basal posterior del lóbulo inferior izquierdo (imagen 237). No se observa derrame pleural ni pericárdico. Aurícula izquierda aumentada de tamaño. Grandes vasos mediastínicos de calibre y trayecto normales. Placas de ateroma hipodensas parietales aórticas. Adenopatía paraesofágica derecha de 11 mm. No se observa otros linfonodos mediastínicos aumentados de tamaño. Linfonodos hiliar derecho de 10 mm. Dilatación de los dos tercios inferiores del esófago, con contenido líquido en el lumen. Imagen esclerótica de 5 mm en el cuerpo vertebral de T12, compatible con un foco de enostosis. Secuelas de fracturas costales.
Impresión diagnóstica: Pequeños nódulos pulmonares derechos, de naturaleza indeterminada. Adenopatía paraesofágica derecha. Engrosamiento pleural focal basal izquierdo, inespecífico. Dilatación auricular izquierda. Ateromatosis aortica.